Tomografía computada de tórax

Hallazgos:
Árbol tráqueo-bronquial principal permeable. Grandes vasos mediastínicos de trayecto y calibre normal. Pulmones bien insuflados. Leve enfisema en lóbulos superiores. Opacidades parchadas de relleno alveolar, reticulares gruesas y en vidrio esmerilado asociado a engrosamiento de septos y cisuras. Adenopatías mediastínicas de hasta 2 cm. prominente adenopatia paraortica derecha baja. Moderado derrame pleural bilateral Corazón de tamaño normal. Cirugía de revascularizacion miocardica, cerclaje de alambre esternal continuo.

Impresión diagnóstica:
Los hallazgos descritos en parénquima pulmonar plantean compromiso neoplásico secundario versus bronconeumonia, correlacionar con datos clínicos. Adenopatías mediastínicas de aspecto neoplasico. Derrame pleural bilateral.